TC de tórax

Antecedentes:
Etapificación de cáncer de sigmoides.

Descripción de hallazgos:
Vía aérea principal permeable. Foco ocupación del espacio aéreo en banda en el segmento apico-posterior del lóbulo superior y en el segmento apical del lóbulo inferior del pulmón izquierdo de bordes irregulares y con algunas pequeñas calcificaciones redondeadas en su interior la mayoría hacia el ápice pulmonar, se asocia a algunas bronquiectasias por tracción y algunos micro-nódulos adyacentes a la lesión. La lesión contacta con la superficie mediastínica, sin imágenes sugerentes de invasión. Leve aumento del tejido adiposo extrapleural en la región apical. No se observan otros focos de condensación pulmonar ni nódulos pulmonares mayores a 5 mm de diámetro. Mínimo enfisema centro-lobulillar bilateral. No se observa derrame pleural. Pericardio fino. Corazón de tamaño normal. Grandes vasos mediastínicos de trayecto y calibre normal. El tronco de la arteria pulmonar mide 25 mm. Ateromatosis calcificada de vasos supraaórticos, aorta y coronarias. Se observan linfonodos aumentado de tamaño. Espondilosis dorsal, no se observan lesiones óseas traumáticas ni destructivas en el esqueleto torácico.

Impresión diagnóstica:
No se observan hallazgos sugerentes de diseminación a tórax primario conocido. Foco de ocupación del espacio aéreo en el lóbulo superior izquierdo, extendiéndose al segmento apical del lóbulo inferior, con signos de cronicidad y que podría estar en contexto de una TBC. Con este estudio no es posible descartar actividad Mínimo enfisema centrolobulillar Ateromatosis de vasos supraaórticos, aorta y coronales.